INFORME DE TC DE TÓRAX

HALLAZGOS:
Árbol traqueobronquial principal permeable. Impactaciones mucosas de la vía aérea distal, especialmente en el lóbulo medio. Dilatación bronquial cilíndrica leve de los lóbulos inferiores. Parénquima pulmonar sin imágenes de condensación ni nódulos sospechosos. Tenues opacidades en vidrio esmerilado periféricas en el lóbulo superior derecho. Pequeño quiste aéreo en el lóbulo inferior derecho de 11 mm. No se observa derrame pleural ni pericárdico. Corazón y grandes vasos mediastínicos sin alteraciones. No se observa linfonodos mediastínicos aumentados de tamaño. Esclerosis y disminución de altura de los cuerpos cervicales bajos, de aspecto degenerativo. Lesiones osteolíticas en el aspecto anterosuperior de C7 y en el 5º arco costal anterior derecho, presentes en estudio previo, sin cambios de tamaño.

IMPRESIÓN:
Lesiones óseas en C7 y costal derecha inespecíficas, estables. Tenues opacidades en vidrio esmerilado en el lóbulo superior derecho, posiblemente inflamatorias.